Tomografía computada de tórax

Hallazgos:
Vía aérea principal permeable. Opacidades en vidrio esmerilado bilaterales en todos los lóbulos, de distribución periférica y peribroncovascular, asociadas a condensaciones en el lóbulo medio y língula. Atelectasias subsegmentarias bibasales. No se observan nódulos sospechosos. No se identifica derrame pleural. Corazón de tamaño normal, sin derrame pericárdico. Leve dilatación del tronco de la arteria pulmonar, mide 30 mm de diámetro. Resto de los grandes vasos mediastínicos de calibre normal. Pequeña adenopatía paratraqueal inferior derecha de 10 mm. Esqueleto torácico sin lesiones traumáticas ni destructivas.

Impresión:
Neumonía multifocal, con patrón típico de COVID-19. Pequeña adenopatía mediastínica, posiblemente reactiva. Leve dilatación del tronco de la arteria pulmonar, hallazgo inespecífico.